TC de tórax

Hallazgos:
Severo derrame pleural izquierdo, con imágenes de septos y adherencias pleurales asociadas, además de leve realce lineal de la pleura. Atelectasia pasiva prácticamente completa del LII y parcial del LSI. La tráquea y ambos bronquios principales son permeables. Campo pulmonar derecho bien insuflados, transparencia conservada. No hay adenopatías mediastínicas. Corazón y grandes vasos del mediastino de calibre normales. Numerosos ganglios epipericárdicos, aunque no superiores a 10 mm. No hay derrame pericárdico. Material de contraste en el interior del esófago torácico. No observo neumotórax.

Impresión:
Derrame pleural izquierdo, con signos de organización.